HALLAZGOS:
Tubo endotraqueal a 25 mm de la carina. Moderado derrame pleural bilateral, con condensación atelectásica de ambos lóbulos inferiores. Vasos mediastínicos de calibre conservado. No se observan linfonodos mediastínicos, hiliares ni parietales aumentados de tamaño. Corazón de tamaño normal. No se observa derrame pericardico. Estructura ósea sin hallazgos significativos.

IMPRESIÓN:
Moderado derrame pleural bilateral, asociado a condensaciones de aspecto atelectásico de ambos lóbulos inferiores.